TC de tórax
Descripción de hallazgos: Tráquea y bronquios principales permeables y de calibre normal. Nódulo de 3 mm de diámetro en el lobulo inferior derecho, sin cambios. No se observan otros nódulos. Superficies pleurales normales. Grandes vasos de configuración y calibre conservado. Corazón de tamaño normal. No se observa linfonodos hiliares o mediastínicos aumentados de tamaño.
Impresión: Pequeño nódulo pulmonar derecho de aspecto tomográfico indeterminado, estable en tamaño.